Hallazgos: Arbol traqueobronquial permeable. Secreciones visibles en el lúmen traqueal. Condensación a nivel de los segmento basales del lóbulo inferior derecho. Escasas bronquiectasias en los lóbulos superiores. Derrame pleural derecho de moderada cuantía. Grandes vasos mediastínicos de calibre normal. Calcificaciones parietales aórticas. Corazón de tamaño normal. Pericardio sin alteraciones. Linfonodo pretraqueal inferior derecho de 9 mm de diámetro. Cálculo biliar calcificado.
Impresión: Condensación en el lóbulo inferior derecho. Derrame pleural derecho. Bronquiectasias en los lóbulos superiores. Ateromatosis cálcica aórtica.